Tomografía computada de tórax

Descripción de hallazgos:
Examen técnicamente adecuado, con buena opacificación de la arteria pulmonar y sus ramas. No se observan defectos de llene en el árbol arterial pulmonar compatibles con trombos. Tronco de la arteria pulmonar de 28 mm de diámetro. Cámaras cardiacas de tamaño conservado, con relación VD/VI < 1. Grandes vasos mediastínicos permeables. Ateromatosis cálcica de la aorta torácica y coronarias. No se observan linfonodos mediastínicos aumentados de tamaño. Superficies pleurales y pericardio sin alteraciones. Voluminosa hernia hiatal, con ascenso de partes del cuerpo y fondo gástrico. Árbol traqueo-bronquial principal permeable. No se observa focos condensación ni nódulos sospechosos. Esqueleto torácico sin lesiones óseas traumáticas ni destructivas. En imágenes de abdomen superior se observa moderada ascitis.

Impresión:
Examen sin evidencias de tromboembolismo pulmonar. Hernia hiatal. Moderada ascitis.